Descripción de hallazgos: Se obtuvo un adecuado nivel de contraste en el tronco de las ramas de la arteria pulmonar, hay moderado artefacto de movimiento respiratorio. Se logra evaluar hasta el nivel segmentario. Tronco de la arteria pulmonar mide 2,7 cm, se observa adecuada permeabilidad tanto de este como sus ramas intra pulmonares, no se observa defectos de llene. Corazón globalmente aumentado de tamaño, la relación de diámetro entre ventrículo derecho y ventrículo izquierdo es menor a 1. Árbol tráqueo bronquial principal permeable, parénquima pulmonar de evaluación limitada por la presencia de artefacto de movimiento, septos engrosados en ambas bases pulmonares y engrosamiento peri bronquial, compatible con compromiso intersticial axial y periférico. Banda atelectásica basal derecha. No observo imágenes sugerentes de infartos pulmonares. En el mediastino persisten abundantes adenopatías para traqueales superiores inferiores subcarinales y en los hilios pulmonares, de similares características que en el estudio previo. Aorta torácica de calibre normal. Derrame pleural bilateral y leve derrame pericárdico. No observo neumotórax. Compromiso de predominio esclerótico del esqueleto torácico, similar a lo visualizado en estudios previos. A nivel del cuello, por debajo del hueso hioides en la línea media anterior, se ve una imagen esférica con densidad metálica ya evidente en estudios previos y que no ha variado significativamente ¿proyectil?
Impresión: Sin evidencias de tromboembolismo pulmonar actual. Persiste adenopatías mediastínicas hiliares bilaterales de similares características que en estudio previo y extenso compromiso de aspecto secundario del esqueleto.